DESCRIPCIÓN DE HALLAZGOS: Los pequeños nódulos pulmonares del segmento anterior de ambos lóbulos superiores y segmento lateral del lóbulo medio no presentan cambios. Banda atelectásica en el segmento basal lateral del lóbulo inferior izquierdo. Se observa progresivo aumento de tamaño de linfonodos paraesofágicos hasta 12 mm (versus 10 mm en examen previo). Signos de trombosis venosa crónica yugular y braquiocefálica izquierdas. Corazón de tamaño normal. Pericardio fino. Distensión de esófago con contenido líquido en su interior. Reservorio de quimioterapia región pectoral izquierda con catéter con extremo distal en vena braquiocefálica izquierda.
IMPRESIÓN DIAGNÓSTICA: Pequeños nódulos pulmonares bilaterales, sin cambios respecto a examen previo. Aumento de tamaño de linfonodos mediastínicos paraesofágicos.